Tomografía computada de tórax
Hallazgos: Tráquea y bronquios principales permeables. No se observan focos de condensación en el parénquima pulmonar. Nódulos en relación a banda parenquimatosa del lóbulo izquierdo, miden 5 y 4 mm, sin cambios. Nódulo del segmento basal lateral del lóbulo inferior izquierdo, mide 4 mm, sin cambios (imagen 214). No se observan nuevos nódulos pulmonares. Pleura y pericardio sin alteraciones. Corazón de tamaño normal. Grandes vasos mediastínicos de calibre y trayecto normales. Leve ateromatosis aortocoronaria y de vasos supraaórticos. No se observan linfonodos mediastínicos ni hiliares mayores a 10 mm. No se observan lesiones óseas destructivas. Catéter venoso central con extremo distal en vena cava superior.
Impresión diagnóstica: Nódulos pulmonares sin cambios. Ateromatosis aorto coronaria y supra aórticos.